Informe de TC de tórax
Antecedentes clínicos de derrame pleural izquierdo en control. Aumento de parámetros inflamatorios. Se dispone de tomografía computada previa del 19 de agosto del 2018 para comparar. Hallazgos. Se ha instalado catéter de drenaje pleural izquierdo tipo pigtail. Menor cuantía del derrame pleural ipsilateral, de 35 mm de espesor siendo previamente de 50 mm. Menor cuantía del derrame pleural derecho respecto del control previo. Importante atelectasia del lóbulo inferior izquierdo y atelectasia subsegmentaria apicoposterior del lóbulo superior ipsilateral. Se han agregado atelectasia subsegmentaria basales del lóbulo inferior derecho. No es visible atelectasia en segmento anterior del lóbulo superior izquierdo en la actualidad. Tráquea y bronquios de calibre normal, permeables. Corazón con leve dilatación ventricular izquierda de 5 cm. Escaso derrame pericárdico sin variación. Miocardio denso respecto de la densidad sanguínea que probablemente corresponda fenómenos de anemia. Arteria pulmonar de calibre normal. Aorta de calibre y trayecto normales. Vena cava superior y tronco vasculares supraaórticos sin cambios. Persisten linfonodos mediastínicos e hiliares bilaterales, sin cambios. Pared torácica sin lesiones. No se han agregado lesiones óseas. Persisten burbujas de gas en relación a hematoma esplénico.
Impresión diagnóstica: Instalación de la drenaje pleural izquierdo. Persiste moderado derrame pleural izquierdo, de menor cuantía respecto del control previo. Atelectasia del lóbulo inferior izquierdo y menor compromiso atelectásico del lóbulo superior ipsilateral. Se han agregado atelectasias subsegmentarias basales a derecha. Persisten burbujas de gas en el hematoma esplénico. Valorar fenómenos infecciosos en evolución. Resto sin variaciones que consignar.